Informe de TC de tórax

Descripción de hallazgos:
Vía aérea principal permeable. Bronquiolectasias cilíndricas en el lóbulo superior izquierdo, asociadas a algunas bandas parenquimatosas y retracción pleural, sugerente de cambios post actínicos. Focos de condensación, principalmente peribroncovasculares, que comprometen lóbulo medio y lóbulo inferior derecho en su totalidad, los que se encuentran además disminuidos de volumen. No se observa nódulos pulmonares sospechosos. Imagen quística aérea subpleural de 6 mm apical derecha, inespecífica. Leve derrame pleural derecho en el lóbulo superior, de contornos convexos. Grandes vasos mediastínicos de calibre conservado. Placas de ateroma calcificadas aórticas y en troncos supraaórticos. Corazón de tamaño normal. Mínima cantidad de líquido pericárdico. Calcificaciones coronarias, del plano valvular aórtico y del anillo mitral. Linfonodos mediastínicos retrotraqueal, paratraqueales inferiores derechos, retrocrurales izquierdos y subcarinales aumentados de tamaño hasta 15 mm. Signos de mastectomía izquierda. Acuñamiento del cuerpo vertebral T12. Riñón izquierdo disminuido de tamaño, con calcificaciones coraliformes.

Impresión diagnóstica:
Extensa condensación bilobar derecha Leve derrame pleural derecho loculado. Adenopatías mediastínicas. Ateromatosis aortocoronaria. Acuñamiento de T12.